TC de tórax

Hallazgos:
Vía aérea principal permeable, de calibre normal. No se observa focos de condensación ni nódulos pulmonares sospechosos, tampoco signos de enfermedad pulmonar intersticial. Pequeño nódulo de 3 mm en el segmento superior del lóbulo inferior derecho (imagen 116). No se identifica derrame pleural. Grandes vasos mediastínicos de calibre normal. Corazón de tamaño normal, no se observa derrame pericárdico. No se observa adenopatías. Linfonodo calcificado paracardíaco derecho. Pequeña hernia hiatal por deslizamiento. Pequeño nódulo de 5 mm en el cuadrante inferior interno de la mama derecha. Sin lesiones óseas de carácter agresivo. Calcificación en el lumen de la vesícula biliar.

Impresión:
Hernia hiatal. Colelitiasis.